Informe de TC de tórax
Descripción de hallazgos: Vía aérea principal permeable. No se observa imágenes de condensación ni nódulos sospechosos. Pequeño nódulo sólido de 5 mm (imagen 231) en el segmento medial del lóbulo medio. Pequeños nódulos calcificados bilaterales, mayores a derecha, benignos. Pequeñas atelectasias subsegmentarias bilaterales. No se observa derrame pleural. Corazón de tamaño normal. No se identifica derrame pericárdico. Ateromatosis coronaria. Grandes vasos mediastínicos de calibre normal. No se observan adenopatías. Linfonodos mediastínicos e hiliares bilaterales calcificados, de aspecto secuelar. Esqueleto torácico sin lesiones traumáticas ni destructivas. Hígado con prominencia cisural e hipertrofia relativa del caudado. Leve mayor atenuación de la raíz del mesenterio.
Impresión: Examen sin evidencia de neumonía. Nódulo sólido del lóbulo medio de naturaleza indeterminada. Leve ateromatosis coronaria. Algunos signos sugerentes de daño hepático crónico.